Informe de TC de tórax
Hallazgos: Examen técnicamente limitado por artefactos de movimiento. En estas condiciones: Se logra adecuado contraste a nivel de arteria pulmonar y ramas segmentarias, para los lóbulos, sin embargo algunas ramas subsegmentarias para los lóbulos inferiores no se opacifican. Dudoso defecto de llene endoluminal que podría corresponder a un trombo en una rama subsegmentaria de la rama para el lóbulo medio. Arteria pulmonar a nivel de la bifurcación de calibre normal, mide 27 mm. Cámaras cardiacas de tamaño aumentado, la aurícula izquierda mide 68 mm. sin desviación de septo y con relación VD/VI menor a 1. Estructuras vasculares elongadas. Árbol tráqueo-bronquial principal permeable. Pulmones hipoinsuflados. Signos de engrosamiento del intersticio axial y periférico asociado a atelectasias bibasales, reticulado periférico y algunos focos de relleno alveolar periféricos. Focos de condensación bibasales. Múltiples nódulos sólidos bilaterales, el mayor de ellos en el LSI mide 26 mm, presenta una distribución difusa. Derrame pleural bilateral de leve cuantía, de baja densidad, mayor a izquierda, el cual tiene un componente cisural. Linfonodo paratraqueal inferior derecho con centro hipodenso, mide 11 mm en el eje menor. Posible dilatación pielocalicial renal derecha.
Impresión: Dudoso tromboembolismo pulmonar agudo de ramas subsegmentarias del lóbulo medio, en este examen con artefacto de movimiento. No se observan signos de sobrecarga de cavidades derechas. Focos de condensación bibasales. Múltiples nódulos sólidos pulmonares bilaterales, considerar implantes secundarios. Adenopatía posiblemente necrótica mediastínica. Signos de posible congestión pulmonar en este examen con pulmones poco insuflados. Cardiomegalia. Derrame pleural bilateral, de leve cuantía a izquierda y laminar a derecha.